TOMOGRAFÍA COMPUTADA DE TÓRAX
HALLAZGOS: Árbol tráqueo-bronquial principal permeable. Grandes vasos mediastínicos de trayecto y calibre normal. Calcificaciones parietales en arco aórtico y aorta descendente. Calcificaciones discretas en válvula aòrtica. Parénquima pulmonar con algunas imágenes en árbol en brote y vidrio esmerilado en segmento apicoposterior del lóbulo superior izquierdo, sin imágenes de condensación. Nódulo calcificado residual de 4.5mm en segmento anterior del lóbulo superior derecho. No se observa derrame pleural. No se observa linfonodos mediastínicos aumentados de tamaño. Ganglios calcificados paratraqueales y en hilio izquierdo. Corazón de tamaño normal, sin derrame pericárdico. Imágenes de abdomen superior muestran signos de daño hepatico cronico e hipertensión portal.
IMPRESIÓN: Bronquiolitis respiratoria del lóbulo superior derecho inicial, probablemente causa infecciosa. Ateromatosis aórtica. Signos de daño hepatico cronico e hipertensión portal.